Informe de TC de tórax

Antecedentes. Insuficiencia respiratoria aguda sobre crónica, cáncer de mama tratado con radioterapia más prótesis mamaria, disfunción ventilatoria, sepsis. Se compara con examen de 2017. Hemos. Vía aérea principal permeable. Secreciones en el lumen de la tráquea. Marcado ascenso del hemidiafragma izquierdo. Atelectasia casi completa del lóbulo inferior izquierdo. Algunos focos de relleno alveolar en el lóbulo inferior derecho y en el segmento superior del lóbulo inferior izquierdo. Leve derrame pleural izquierdo. No se observa neumotórax. Calcificaciones parietales aórticas. Dilatación del arco aórtico distal hasta 36 mm. Dilatación del tronco arteria pulmonar, mide 34 mm. Corazón de tamaño conservado. Calcificación del anillo mitral y de las arterias coronarias. No se observa derrame pericárdico. No se observa adenopatías. Catéter central derecho con extremo distal en la unión cavoatrial. Sonda enteral avanzada a estómago. Prótesis mamaria izquierda, con calcificaciones en la periferia. Esclerosis y fracturas por aplastamiento del tercero, cuarto y sexto cuerpos vertebrales dorsales. Fragmentación de la clavícula izquierda, con gruesas calcificaciones en la porción medial.

Impresión:
Atelectasia del lóbulo inferior izquierdo. Focos de relleno alveolar bilaterales, que pueden corresponder a neumonía. Leve derrame pleural izquierdo. Ateromatosis aortocoronaria. Esclerosis y fracturas vertebrales dorsales superiores y en clavícula izquierda.